Descripción de hallazgos: Se obtuvo buena opacificación de la arteria pulmonar y sus ramas, hay severo artefacto de movimiento respiratorio lo que limita la valoración. En estas condiciones no se demostró defectos netos sugerentes de tromboembolia. El tronco de la arteria pulmonar mide 23 mm. Corazón aumentado de tamaño, con índice de relación VD/VI < 1. Como variante anatómica se identifica origen de la arteria carótida común izquierda a partir del tronco braquiocefálico derecho. Resto de grandes vasos mediastínicos de calibre y trayecto normales. Calcificaciones parietales aórticas. Leve derrame pleural bilateral mayor a derecha. Pericardio sin alteraciones. Arbol traqueo-bronquial principal permeable. Atelectasias pasivas parcial del lóbulo medio, segmentos basales del LID y segmento inferior de la língula. No se identifican linfonodos mediastínicos aumentados de tamaño. No se observan lesiones óseas de aspecto agresivo. Fracturas antiguas costales izquierdas, sin cambios. Ascitis leve.
Impresión: Examen con limitaciones técnicas, negativo para TEP. Leve derrame pleural bilateral, atelectasia bibasal. Ateromatosis aórtica. Leve ascitis.